Descripción de hallazgos: Vía aérea principal permeable. No se observa imágenes de condensación. Leve enfisema paraseptal y centrolobulillar de lóbulos superiores. Persisten nódulos pulmonares bilaterales, algunos de ellos en vidrio esmerilado, los mayores de hasta 6 mm., sin cambios. Tenues densidades centrolobulillares, principalmente en la periferia de los lóbulos superiores. No se observa derrame pleural ni neumotórax. Grandes vasos mediastínicos de calibre conservado, con placas de ateroma parcialmente calcificadas parietales aórticas y en troncos supraaórticos. Corazón de tamaño normal. Calcificaciones en arterias coronarias. Persisten adenopatías infraclaviculares izquierdas y retrocrurales, sin cambios significativos de tamaño respecto a examen previo. Además hay aumento de tamaño de linfonodos prevasculares, a modo de ejemplo actualmente uno de ellos mide 14 mm y previamente medía 4 mm.
Impresión diagnóstica: Adenopatías infraclaviculares izquierdas, retrocrurales y mediastínicas. Considerar sindrome linfoproliferativo. Enfisema pulmonar. Signos de bronquiolitis respiratoria, probablemente asociada a hábito tabáquico. Nódulos pulmonares bilaterales de naturaleza indeterminada. Ateromatosis cálcica aórtica, de troncos supraaórticos y de arterias coronarias.